TC de tórax

Descripción de hallazgos:
Vía aérea principal y bronquios segmentarios permeables. Compromiso difuso de la vía aérea principal y de vía aérea pequeña, caracterizado por engrosamiento parietal bronquial bilateral, asociado a bronquiectasias y bronquielectasias, con algunas imágenes densas intraluminales de bronquielectasias y nódulos centrolobulillares. Condensación mal definida basal izquierda, con halo en vidrio esmerilado y árbol en brote bibasal., que no estaba presente en el estudio anterior. Bronquiectasias por tracción y bandas cicatriciales en ambos lóbulos superiores. Patrón de atenuación en mosaico bilateral con aspecto de atrapamiento aéreo. Enfisema centrolobulillar bilateral leve. No se observa derrame pleural. Corazón de tamaño normal. Tronco de la arteria pulmonar de calibre normal. Dilatación de aorta ascendente, mide 44 mm. Calcificación parietal aórtica y de arterias coronarias. No se observan adenopatías mediastínicas. Alteración en el patrón trabecular de vértebras T9, T11 y T12, con componente de partes blandas asociado en T12; primera y cuarta costilla derecha, y sexta costilla izquierda. con lesiones mal definidas, escleróticas, que reemplazan el trabeculado normal, de aspecto blástico. Nódulos renales bilaterales, a derecha exofítico, con densidad 63 UH sin contraste de 13 mm de diámetro, y a izquierda de densidad líquida, que impresiona quístico, de 19mm.

Impresión:
Bronquiectasias bilaterales, signos inflamatorios bronquiales e impactación mucosa de la vía aérea. Los cambios cicatriciales apicales sugieren secuelas de infección por micobacterias. Signos de bronquiolitis contrictiva. Foco de condensación en el lóbulo inferior izquierdo de reciente aparición, que debe corresponder a un foco inflamatorio. Lesiones blásticas en vértebras lumbares y costales sospechosas de un compromiso secundario. Leve dilatación de aorta ascendente. Nódulos renales bilaterales. El derecho podría corresponder a una lesión sólida.